INFORME DE TC DE TÓRAX
HALLAZGOS: Aorta torácica de calibre normal. La aorta ascendente no presenta calcificaciones. Calcificación leve del arco aórtico y de la aorta descendente. Calcificación severa de arterias coronarias. Corazón de tamaño normal. No hay adenopatías hiliares o mediastínicas. Tráquea y los bronquios principales son permeables. Parénquima pulmonar parcialmente expandidos, con enfisema leve en lóbulos superiores. Pequeña opacidad relleno alveolar periférica del segmento inferior de la língula posiblemente atelectásica. No observo contacto de la cara posterior del esternón con estructuras cardio vasculares mayores.
IMPRESIÓN: Calcificación coronaria severa, calcificación aórtica leve, sin compromiso de la aorta ascendente. Leve enfisema pulmonar.